Informe de TC de tórax

Descripción de hallazgos:
Examen técnicamente adecuado, con buena opacificación de la arteria pulmonar y sus ramas. Se observan defectos de llene centrales en las arterias segmentarias apical, anterior y posterior del lóbulo superior derecho y de los segmentos basales del lóbulo inferior, con dilatación de estas última. También existe defecto de llene central de la arteria segmentaria anterior del lóbulo superior izquierdo y de los segmentos basales del lóbulo inferior izquierdo. Los hallazgos anteriormente descritos son compatibles con trombos agudos segmentarios. Tronco de la arteria pulmonar de 25 mm de diámetro. Cámaras cardiacas de tamaño conservado, con relación VD/VI < 1. Grandes vasos mediastínicos sin alteraciones. No se observan linfonodos mediastínicos aumentados de tamaño. Superficies pleurales y pericardio sin alteraciones. Árbol traqueo-bronquial principal permeable. Atelectasias subsegmentarias basales derechas. No se identifican imágenes de condensación ni nódulos sospechosos. Esqueleto torácico sin evidencia de lesiones traumáticas ni destructivas evidentes. En los cortes superiores del abdomen se identifica importante esteatosis hepática difusa y nefrolitiasis derecha.

Impresión:
Tromboembolismo pulmonar agudo multisegmentario bilateral, sin signos de sobrecarga ventricular derecha.